Informe de TC de tórax
Descripción de hallazgos: Tráquea y bronquios de calibre normal, permeables. Escasas imágenes de enfisema paraseptal y centrolobulillar en lóbulos superiores. Bandas lineales parenquimatosas en lóbulo medio y lóbulo inferior derecho, probablemente secundarias a ascenso y lobulación de la cúpula diafragmática derecha. Corazón de tamaño normal. Arteria pulmonar de calibre normal. Calcificaciones en arterias coronarias. Aorta de calibre y trayecto normales, con placa ateroma calcificadas en el cayado. Vena cava superior y tronco vasculares supraaórticos de calibres conservados. No se identifican adenopatías mediastínicas ni axilares. No hay evidencias de lesiones óseas. Cambios degenerativos de la columna dorsal. Lesiones hepáticas hipervasculares de hasta 13 mm y lesión quística de paredes densas de 17 mm cortical renal derecho no caracterizables en el presente estudio.
Impresión diagnóstica: Leve enfisema pulmonar paraseptal y centrolobulillar de predominio en ambos lóbulos superiores. Ascenso de la cúpula frénica derecha con fenómenos de atelectasia pasiva en parénquima pulmonar basal. Ateromatosis aortocoronaria.